Antecedentes clínicos: Antecedentes clínicos: Síndrome consuntivo.
Hallazgos: Vía aérea central principal permeable. Engrosamiento bronquial. Disminución de volumen del campo pulmonar izquierdo. Consolidación lobar superior izquierda, lesiones cavitadas apicales y extensas bronquiectasias que comprometen prácticamente la totalidad del lóbulo superior izquierdo y la língula. Además se aprecian múltiples nódulos en todo el resto del pulmón izquierdo, con algunas áreas que impresionan de patrón milliar. En campo pulmonar derecho se identifican numerosos nódulos pulmonares de configuración tipo árbol en brote que comprometen el lóbulo superior derecho, segmento medial del lóbulo medio y segmento superior del lóbulo inferior derecho. Un foco nodular de mayor tamaño de 14 mm se ubica en el segmento posterior del lóbulo superior derecho. Múltiples adenopatías hiliares bilaterales y mediastínicas prevasculares, paraaórticas, paratraqueales superiores e inferiores bilaterales y subcarinales de hasta 16 mm. No se observa derrame pleural ni pericárdico. Corazón de tamaño conservado. Grandes vasos mediastínicos de calibre normal. Aorta torácica con leve calcificación parietal en el arco. Tronco de la arteria pulmonar levemente dilatado, mide 30 mm. Dudoso defecto de llene en la rama arterial de la arteria pulmonar para el segmento basal posterior derecho que parece corresponder a artefacto de flujo. Esqueleto torácico sin lesiones de aspecto agresivo evidentes.
Impresión diagnóstica: Hallazgos pulmonares sugerentes de infección por TBC pulmonar activa, con signos de diseminación hematógena (miliar) y diseminación endobronquial (árbol en brote). Cavitaciones, bronquiectasias y de consolidación en lóbulo superior derecho. Múltiples adenopatías mediastínicas e hiliares bilaterales, posiblemente reactivas. Leve dilatación del tronco de la arteria pulmonar. Leve ateromatosis aórtica.